Tomografía computada de tórax

Descripción de hallazgos:
Árbol traqueo-bronquial principal permeable. En el segmento ápicoposterior de lóbulo superior izquierdo un nódulo subsólido de 9 mm y otro sólido de 3 mm (imagen 74). Leve enfisema paraseptal apical. No se observan focos de condensación, derrame pleural ni neumotórax Corazón de tamaño normal, sin derrame pericárdico. Calcificaciones coronarias. Grandes vasos mediastínicos de trayecto y calibre normales. Mínima ateromatosis cálcica de vasos supraaórticos. No se observan linfonodos mediastínicos aumentados de tamaño. No se observan lesiones óseas de aspecto agresivo. Nódulo hipodenso exofítico renal derecho, inespecífico.

Impresión diagnóstica:
Nódulos pulmonares en el lóbulo superior izquierdo, uno de ellos subsólido. Se sugiere controlar en 6-12 meses. Enfisema pulmonar. Ateromatosis coronaria y de vasos supraaórticos.